Tomografía computada de tórax
Descripción de hallazgos: Vía aérea principal permeable. No se observa imágenes de condensación. Algunos focos de enfisema paraseptal en los lóbulos superiores. Nódulo de 2 mm paracisural derecho. No se observa derrame pleural ni neumotórax. Grandes vasos mediastínicos de trayecto y calibre normales. Corazón de tamaño normal. Linfonodos mediastínicos de tamaño normal. Hemidiafragma izquierdo elevado.
Impresión diagnóstica: Leve enfisema pulmonar. Pequeño nódulo paracisural derecho que pudiera corresponder a linfonodo intrapulmonar.